Descripción de hallazgos: Tráquea y bronquios principales permeables. Pulmones bien expandidos, sin nódulos sospechosos. Bronquiectasias cilíndricas en ambos lóbulos inferiores. Atelectasias planas en los segmentos basales de ambos lóbulos inferiores. No observo signos de linfangitis. No hay adenopatías o masas mediastínicas. Los grandes vasos mediastínicos y el corazón presentan características normales.
Impresión diagnóstica: Sin evidencias de diseminación torácica.